Informe de TC de tórax

Hallazgos:
Artefacto de movimiento, lo que degrada la calidad de la imagen. Tráquea y bronquios principales permeables. Tubo endotraqueal con extremo a aproximadamente 22 mm de la carina. Leve derrame pleural bilateral algo mayor a izquierda, de leve mayor cuantía que en examen previo. Atelectasia parcial de los lóbulos inferiores. No se observa neumotórax. Aorta permeable y de calibre conservado, con extensas placas de ateroma parcialmente calcificadas parietales. Y en troncos supraaórticos. Tronco de la arteria pulmonar mide aproximadamente 33 mm. Corazón globalmente aumentado de tamaño. Calcificaciones en arterias coronarias. Stent en coronaria derecha. No se observa derrame pericárdico. No se observa colecciones mediastínicas. Linfonodos mediastínicos de tamaño normal. Catéter venosos yugular derecho con extremo en vena cava superior. Sonda enteral con extremo infradiafragmático.

Impresión:
Leve aumento del derrame pleural bilateral algo mayor que en examen previo. Resto sin variaciones.